Informe de TC de tórax

Descripción de hallazgos:
Árbol traqueobronquial principal permeable. Grandes vasos mediastínicos de trayecto y calibre normal. La masa del lóbulo superior derecho presenta un aumento de su diámetro mayor, actualmente mide 4.7 cm (previo 3.7 cm). Nódulos calificados de 7 mm en segmento basal medial de LID y de 2 mm en segmento lingular superior de LSI , sin cambios Enfisema centrolobulillar con predominio en lóbulos superiores, sin cambios. No se observa derrame pleural. No se observa linfonodos mediastínicos aumentados de tamaño. Corazón de tamaño normal. Barras de fijación en columna lumbar.

Impresión:
Ca pulmonar, con aumento de tamaño respecto a examen anterior. Pequeños nódulos calcificados de aspecto benigno.